INFORME DE TC DE TÓRAX

DESCRIPCIÓN DE HALLAZGOS:
Vía aérea principal permeable. Leve enfisema pulmonar paraseptal. No se observa condensaciones ni nódulos mayores 5 mm. Bandas atelectásicas en los lóbulos inferiores. Líquido pleural laminar izquierdo. Grandes vasos mediastínicos permeables y de calibre normal. Algunas placas de ateroma hipodensas en la aorta. Corazón de tamaño normal, no se observa derrame pericárdico. Linfonodos mediastínicos e hiliares de tamaño normal. Catéter yugular derecho con extremo distal en vena cava superior. Extensas lesiones osteolíticas con componente de partes blandas en los cuerpos vertebrales T11 y L1, que se extienden al canal raquídeo, los agujeros de conjunción adyacentes y la musculatura paravertebral, con mayor compromiso de L1. También hay compromiso osteolítico con lesiones pequeñas en el esternón y restantes cuerpos vertebrales dorsales. Mínimo enfisema partes blandas dorsolumbar.

IMPRESIÓN:
Compromiso óseo secundario, según lo descrito. Enfisema pulmonar. Mínima ateromatosis aórtica. Derrame pleural laminar izquierdo. Leve enfisema de partes blandas dorsal.